Informe de TC de tórax

Hallazgos:
Tráquea y bronquios principales permeables. Nódulo de 3 mm en el segmento anterior del lóbulo superior derecho. Nódulo de 3 mm en segmento posterior del lóbulo superior izquierdo. Nódulo calcificado, de 4 mm en lóbulo inferior derecho. No hay derrame pleural ni pericárdico. Aorta y arteria pulmonar de calibre normales. No se encontró adenopatías mediastínicas hiliares ni supraclaviculares. Calcificación de la aorta a nivel del arco. Adenopatías paracardíacas anteriores de 10 mm cada una (2).

Impresión diagnóstica:
Adenopatías paracardíacas. Pequeños nódulos pulmonares de aspecto indeterminado.